DESCRIPCIÓN DE HALLAZGOS:
Árbol traqueo bronquial principal permeable. Pulmones adecuadamente insuflados. No se observan focos de condensación. Nódulo sólido de 5 mm en el segmento ánteromedial del lóbulo inferior izquierdo (Imagen 105). Dos nódulos de 4 mm en el segmento lateral del lóbulo medio (Imagen 81) y en el segmento basal lateral del lóbulo inferior derecho (Imagen 93). Nódulo de 3 mm calcificado en el segmento ápico-posterior izquierdo, benigno (Imagen 31). No se observan otros nódulos mayores a 3 mm. Tenues opacidades subpleurales en lóbulo medio e inferior derecho de aspecto inespecífico Superficies pleurales y pericardio sin alteraciones. Corazón de tamaño normal. No se observan linfonodos mediastínicos mayores de 10 mm. Esqueleto torácico sin lesiones traumáticas ni destructivas. Cambios degenerativos en columna dorsal. Atelectasia subsegmentaria en língula. Nódulos tiroideos bilaterales.

IMPRESIÓN:
Pequeños nódulso pulmonares de aspecto indeterminado. Ateromatosis aórtica. Bocio multinodular.